Tomografía computada de tórax

Hallazgos:
Árbol tráqueo-bronquial principal permeable. No se observa nódulos pulmonares sospechosos. Han desaparecido los focos de relleno alveolar y las opacidades en vidrio esmerilado descritas en exámenes previos. No se observa derrame pleural. Corazón de tamaño normal. Pericardio sin alteraciones. Grandes vasos mediastínicos de trayecto y calibre conservado. No se observa linfonodos mayores a 10 mm. No se observa lesiones óseas traumáticas ni destructivas en el esqueleto torácico. Disminución difusa de la densidad hepática.

Impresión diagnóstica:
Resolución de las opacidades alveolares descritas en exámenes previos. Esteatosis hepática difusa.